TC de tórax
Hallazgos: Aorta torácica de calibre conservado en todos sus segmentos, levemente elongada, no hay signos de hematoma mural aortico agudo, tampoco se observa flap de disección, se encuentra permeable. Tronco de la arteria pulmonar de 33 mm de diámetro, permeable. Corazón de tamaño normal. No se observa linfonodos hiliares ni mediastinicos aumentados de tamaño. Superficies pleurales y pericardio sin alteraciones. No hay derrame pleural ni pericárdico, tampoco neumotórax. Árbol traqueo-bronquial principal permeable. Pulmones adecuadamente insuflados, sin imágenes de condensación ni nódulos sospechosos.
Impresión: Dilatación del tronco de la arteria pulmonar que podría estar en el contexto de hipertensión pulmonar.